Informe de TC de tórax
Descripción de hallazgos: Árbol traqueo bronquial principal permeable. Atelectasias subsegmentarias en lóbulo medio, língula y lóbulo inferior izquierdo. No se observan nódulos. Superficies pleurales y pericardio sin alteraciones Corazón de tamaño normal. Ateromatosis coronaria. Grandes vasos mediastínicos de calibres y trayectos normales. Catéter venoso central yugular derecho con extremo distal en vena cava superior. Ateromatosis en cayado aórtico, aorta descendente y en porciones visibles troncos supraaórticos y aorta abdominal. No se observan linfonodos hiliares ni mediastínicos aumentados de tamaño. Patología degenerativa de columna cervico - dorsal y desviación escoliótica de columna dorsal de vértice derecho. No se observa una masa de aspecto agresivo. Imagen ovalada con contenido líquido en la región subacromial derecha, con una calcificación en el interior. Hernia hiatal, con fondo y parte del cuerpo gástrico ascendidos al tórax. Leve enfisema de partes blandas paravertebrales derechas inferiores, neumoperitoneo y leve neumorraquis, posiblemente en contexto postquirúrgico. Glándula tiroides heterogénea, con una calcificación puntiforme en el lóbulo derecho. Líquido peritoneal laminar en goteras parietocólicas. Divertículos de colon. Hernia de la línea media supraumbilical.
Impresión: Estudio sin evidencia de diseminación torácica. Ateromatosis aórtica y coronaria. Hernia hiatal. Posible bursitis subacromial derecha.